TC de tórax

Hallazgos:
Vía aérea principal permeable. Engrosamiento parietal bronquial difuso, hallazgo dentro de lo esperable para la edad de la paciente. Tenues nódulos centrolobulillares bilaterales dispersos, posiblemente impactaciones mucosas. Atelectasias subsegmentarias bibasales. No se observan nódulos de aspecto sospechoso. No se observa derrame pleural ni pericárdico. Grandes vasos del mediastino permeables, de calibre normal. Ateromatosis aortocoronaria. Corazón de tamaño normal. Linfonodos mediastínicos de tamaño conservado. Compromiso neoplásico esclerótico secundario en las vértebras T2, T5, T7 y T10.

Impresión:
Compromiso neoplásico secundario vertebral multisegmentaria. Ateromatosis aortocoronaria.